TOMOGRAFÍA COMPUTADA DE TÓRAX
HALLAZGOS: Árbol tráqueo-bronquial principal permeable. Grandes vasos mediastínicos de trayecto y calibre normales, con placas de ateroma calcificadas aórticas y en troncos supraaórticos. Enfisema centrolobulillar en lóbulos superiores. Nódulo sólido de 13 mm en segmento apicoposterior del lóbulo superior izquierdo (previo 9 mm). Nódulo subpleural de 8 mm en segmento apicoposterior del lóbulo superior izquierdo, que ha aumentado de tamaño respecto a examen previo. Una adenopatía mediastínica alta izquierda ha aumentado de tamaño y actualmente se observa como una masa sólida de 40 x 39 mm, de contornos lobulados, que se extiende al pulmón izquierdo, y engloba las estructuras vasculares adyacentes, las que se encuentran permeables. Pequeñas imágenes nodulares menores de 2 mm en el lóbulo superior derecho sin cambios. No se observa derrame pleural. Linfonodos mediastínicos aumentados de tamaño hasta 16 mm paratraqueales superior e inferior izquierdos y en la ventana aortopulmonar. Adenopatía cervical inferior izquierda. Corazón de tamaño normal. Nódulo mamario izquierdo parcialmente calcificado de 7 mm, sin cambios. Catéter yugular derecho con extremo en aurícula derecha.
IMPRESIÓN: Nódulos sólidos pulmonares izquierdos de mayor tamaño que en examen previo. Masa mediastínica izquierda con aspecto de un conglomerado de adenopatías. Adenopatías mediastínicas y cervical izquierda. Ateromatosis cálcica de aorta y troncos supraaórticos.